Descripción de hallazgos:
Vía aérea principal permeable. Regresión casi total de las opacidades de condensación del lóbulo superior e inferior izquierdo, persistiendo actualmente sólo tenues opacidades en vidrio esmerilado en el segmento ápico-posterior del lóbulo superior izquierdo y en el segmento apical del lóbulo inferior izquierdo. Pequeños nódulos pulmonares inespecífocos, el de mayor tamaño de de 5 mm en el segmento apical del lóbulo inferior izquierdo, sin cambios (imagen 166). Leve enfisema paraseptal bilateral. Superficies pleurales lisas, no hay derrame pleural. Corazón de tamaño normal. Prótesis valvular tricuspidea. Electrodos epicárdicos. Grandes vasos del mediastino permeables, de calibre normal. Linfonodos mediastínicos de tamaño normal. Esqueleto torácico sin alteraciones significativas. Suturas de esternotomía continuas.

Impresión:
Regresión casi total de las opacidades de condensación izquierdas, persistiendo tenues opacidades en vidrio esmerilado en los sitios descritos. Nódulo pulmonar izquierdo de naturaleza indeterminada, sin cambios. Leve enfisema paraseptal.